Antecedentes:
Obs neoplasia vesicular.

Hallazgos:
Tráquea y bronquios permeables. No se observan focos de condensación o nódulos sospechosos. Superficies pleurales sin engrosamientos o derrame. Aorta torácica y arteria pulmonar de calibre conservado. Corazón de tamaño normal. No se observan adenopatías hiliares o mediastínicas. Linfonodos cervicales inferiores y axilares normales. Ganglio axilar izquierdo calcificado. Estructura ósea sin lesiones destructivas o infiltrativas.

Impresión:
Examen sin hallazgos sugerentes de diseminación en el tórax.